Informe de TC de tórax
Hallazgos: Examen técnicamente adecuado, con buena opacificación de la arteria pulmonar y sus ramas. Leve artefacto de movimiento pulmonar. No se observan defectos de llene en el árbol arterial pulmonar compatibles con trombos. Tronco de la arteria pulmonar de 31 mm de diámetro. Cardiomegalia global.con relación VD/VI < 1. No se observa derrame pericárdico. Grandes vasos mediastínicos sin alteraciones. No se observan linfonodos mediastínicos aumentados de tamaño. Árbol traqueo-bronquial principal permeable. No se observa imágenes de condensación ni nódulos. Atelectasias subsegmentarias bibasales. Mínima cantidad de derrame pleural bilateral Esqueleto torácico sin lesiones.
Impresión diagnóstica: Examen sin evidencias de tromboembolismo pulmonar. Atelectasias subsegmentarias bibasales, que impresionan en contexto postquirúrgico reciente. Mínima cantidad de derrame pleural bilateral